Hallazgos: Tráquea y bronquios principales permeables, con algunas secreciones en su lumen. No se observan condensaciones ni nódulos sospechosos. Bandas atelectásicas en lóbulo medio, língula y bibasales. No se observa derrame pleural. Corazón de tamaño normal. No se observa derrame pericárdico. No se visualiza la vena cava inferior. Dilatación de la vena ácigos y de su cayado, sin cambios. Dilatación del tronco de la arteria pulmonar hasta 33 mm. Linfonodos mediastínicos menores a 10 mm, algunos calcificados. Nódulo hipodenso tiroideo derecho de 38 mm, con calcificaciones sin cambios significativos.
Impresión diagnóstica: Examen sin cambios significativos.